TC DE TÓRAX
HALLAZGOS: Se obtiene contraste adecuado del tronco de la arteria pulmonar y sus ramas. Aumento de calibre del tronco de la arteria pulmonar, el que mide 34 mm y se observa permeable, al igual que sus ramas principales y segmentarias. Cardiomegalia global asociada a reflujo venoso de vena cava inferior, sugerentes de insuficiencia cardiaca con bajo débito. Calcificaciones de arteria coronaria izquierda y derecha. Aorta y ramas principales de calibre normal. Reflujo venoso de vena cava inferior, sugerente de insuficiencia cardiaca. Arbol traqueobronquial principal permeable. Derrame pleural bilateral, importante asociado a atelectasias pasivas bilaterales. Tubo traqueal con su extremo a 7 cm de la carina. Catéter venoso central yugular derecho con su extremo en vena cava superior. Desfibrilador automático implantable en pared torácica superior izquierda, con electrodos ingresando por vía subclavia izquierda y con sus extremos en ventrículo derecho y pared del VI a través del seno coronario. Sonda nasogástrica. Ascitis perihepática y periesplénica.